TC de tórax

Hallazgos:
Árbol tráqueo-bronquial principal permeable. Pulmones bien insuflados, sin imágenes de condensación ni nódulos. Enfisema centrolobulillar y paraseptal bilateral, de predominio paraseptal hacia los lóbulos superiores. Atelectasia subsegmentaria basal izquierda. Grandes vasos mediastínicos de trayecto y calibre normal. Corazón de tamaño normal. No se observa derrame pleural ni derrame pericárdico. No se observa linfonodos mediastínicos aumentados de tamaño. Esqueleto óseo sin lesiones destructivas ni infiltrativas.

Impresión:
Enfisema pulmonar.